Hallazgos:
Árbol tráqueo-bronquial principal permeable. Grandes vasos mediastínicos de calibre normal. Arteria carótida común izquierda emerge del tronco arterioso braquiocefálico (variante anatómica). Pulmones bien insuflados, sin imágenes de condensación. Nódulos pulmonares han disminuido en numero, actualmente solo se observan 3 nódulos paracisurales sin cambios en relación a TAC de Tórax previo. Linfonodos mediastínicos de tamaño conservado. No se observa derrame pleural. Corazón de tamaño normal.

Impresión:
Disminución en número de los nódulos pulmonares descritos en estudio previo.